Tomografía computada de tórax
Hallazgos: Insuflación pulmonar adecuada. Tenues densidades centrolobulillares en ambos pulmones preferentemente en los lóbulos superiores compatible con una bronquitis respiratoria del fumador. El árbol traqueo bronquial principal se observa permeable. Abundante placas calcificadas en las paredes aórticas. Calcificación del anillo de la válvula mitral. Nódulo de 2.4 mm en el segmento basal anterior del lóbulo inferior derecho. En mediastino se observa algunos linfonodos paratraqueales, el mayor de ellos de aproximadamente 12 mm medial al cayado de los ácigos. También se observa algunos linfonodos prevasculares, el mayor de aproximadamente 6 mm en el eje menor.
Impresión: Ateromatosis cálcica aórtica. Las densidades centrolobulillares descritas pueden corresponder a una bronquiolitis respiratoria del fumador. Nodulo de naturaleza indeterminada en el lobulo inferior derecho.